Informe de TC de tórax

Hallazgos:
Árbol traqueo-bronquial principal permeable. Leve engrosamiento de las paredes bronquiales. Múltiples focos parcheados de condensación bilaterales, con distribución predominantemente peribroncovascular, algunos perilobulillares, con áreas de vidrio esmerilado y preservación de la arquitectura pulmonar, la mayoría ubicados en las regiones superiores de los campos pulmonares, el de mayor tamaño en el lóbulo medio. También hay algunos pequeños focos de condensación en los lóbulos inferiores. Respecto a TC de abril de 2014, todos los focos previamente descritos han desaparecido y han aparecido en las ubicaciones actualmente descritas. Nódulo de 4 mm en segmento anterior del lóbulo superior derecho. Superficies pleurales y pericardio sin alteraciones. Corazón de tamaño normal. Grandes vasos mediastínicos de trayecto y calibre normales. El tronco de la arteria pulmonar mide 27 mm. Linfonodos paratraqueales inferiores derechos, subcarinales y periaórticas de hasta 10 mm. Esqueleto torácico sin lesiones. Pequeñas hernias diafragmáticas posteriores con contenido adiposo.

Impresión:
Condensaciones multifocales bilaterales. Su distribución y el patrón migratorio del compromiso plantean el diagnóstico de neumonía organizada. Pequeño nódulo pulmonar derecho de naturaleza indeterminada.